Hallazgos:
Vía aérea principal permeable. Finas opacidades reticulares pulmonares periféricas de predominio basal y mayores a derecha, sin cambios. Nódulo calcificado en lóbulo superior derecho, benigno. Los nódulos cisurales, basal lateral del LID (imagen 215) y en el segmento apicoposterior de LSI (imagen 86), descritos en el examen previo, no presentan cambios. Opacidad nodular de 6 mm en segmento basal lateral del LII, sin cambios respecto a examen previo. No han aparecido nuevos nódulos sopechosos. No se observa derrame pleural. Grandes vasos mediastínicos permeables y de calibre conservado. Arterias bronquiales, sin cambios. Corazón de tamaño normal. Linfonodos mediastínicos de hasta 7 mm, sin cambios. Lesión nodular paraesternal derecha de 6 mm, que realza con la administración de contraste. Reservorio de quimioterapia subcutáneo pectoral derecho con catéter con extremo distal insinuado en aurícula derecha. Esqueleto torácico sin lesiones destructivas. Resto del examen sin cambios significativos.

Impresión:
Resolución de las opacidades en vidrio esmerilado descritas previamente. Nódulos pulmonares bilaterales y opacidad nodular basal izquierda sin cambios. Tenues cambios fibróticos pulmonares bibasales estables. Nódulo superficial para-esternal izquierdo. Puede ser útil caracterizar con ultrasonido.